TC de tórax
Hallazgos: El compromiso pulmonar multifocal impresiona de mayor cuantía en forma bilateral. El nódulo del lóbulo superior derecho mide 25,8 mm (anteriormente medía 21mm). El nódulo del segmento superior del lóbulo inferior derecho mide 25,6 mm (anteriormente medía 18 mm). El nódulo del lóbulo inferior izquierdo mide 41,4 mm (anteriormente medía 25 mm). No se observan adenopatías mediastínicas. Grandes vasos mediastínicos de calibre conservado, permeables. Corazón levemente aumentado de tamaño.
Impresión: Aumento del compromiso pulmonar multifocal y aumento de tamaño de los nódulos del pulmón derecho medidos en estudios previos. INFORME PACIENTE PROTOCOLO SEGÚN RECIST LESIONES TARGET Nº Órgano Subsitio Medidas (mm) 1 Pulmón LID (segmento superior) 25,8 2 Pulmón LSD 25.6 3 Pulmón LII 41.4 4 5 6 7 8 9 10 Sumatoria Total 92,8 LESIONES NO TARGET Nº Órgano Subsitio 1 Pulmón Difuso Presente Ä LESIONES NUEVAS Nº Órgano Subsitio Medidas (mm) 1 no 2 3